Tomografía computada de tórax

Hallazgos:
Tráquea y bronquios principales permeables. Pequeño traqueocele posterolateral izquierdo. Enfermedad pulmonar difusa fibrosante caracterizada por retículo, bronquiectasias por tracción y áreas de incipiente panal , alteraciones que se distribuyen mayoritariamente hacia las bases y la língula. Además se observan áreas de vidrio esmerilado, y algunas areas derelleno alveolar algo mas predominantea izquierda. Superficie pleural y pericárdica sin alteraciones. Grandes vasos mediastínicos de trayecto calibre normal. Ateromatosis aórtica de vasos supraaórticos. Corazón de tamaño normal, con calcificaciones coronarias. Adenopatías paratraqueal baja derecha, paratraqueal alta y baja izquierda, paraaórticas, subaórticos, de hasta 15 mm. Además existen dos adenopatías calcificadas paratraqueal derecha baja y hiliar derecha. Esqueleto torácico sin evidencia de lesiones de aspecto agresivo ni traumáticas.

Impresión diagnóstica:
Enfermedad pulmonar difusa fibrosante. Pequeños focos de relleno alveolar, algo mayor en lobulo inferior izquierdo. Adenopatías mediastínicas, algunas calcificadas, inespecíficas. Ateromatosis aórtica, de vasos supraaórticos y coronaria.